TC de tórax

Hallazgos:
Vía aérea central permeable. Extenso compromiso pulmonar caracterizado por vidrio esmerilado de predominio periférico en todos los lóbulos, mayor a derecha, donde se acompaña de algunos focos de condensación. No se observa derrame pleural. Grandes vasos mediastínicos de calibre normal. Corazón de tamaño normal. No se observa derrame pericárdico, tampoco se observaron adenopatías. Calcificaciones parietales aórticas y en arterias coronarias. No se observan lesiones óseas de carácter agresivo.

Impresión:
Neumonía multifocal con características muy sugerentes de neumonía por Covid 19. Ateromatosis aortocoronaria.